Informe de TC de tórax
Descripción de hallazgos: Se observa algunas bandas atelectásicas en las bases pulmonares. El foco de condensación que se observaba en segmentos basales del lóbulo izquierdo ha disminuido de tamaño en forma significativa. Se ha retirado el drenaje pleural derecho, el que estaba insinuado en el plano de la cisura. Ha aparecido un pequeño derrame pleural encapsulado en el sector posterior y medial del tercio superior de la cavidad pleural derecha. Hacia caudal el derrame pleural derecho es laminar. El árbol tráqueo-bronquial principal se observa permeable. Las estructuras vasculares mediastínicas no presentan alteraciones. Corazón de tamaño normal.